TC de tórax
Antecedentes clínicos: PT 27 semanas, sospecha de genopatía, hipertensión pulmonar, sospecha de ventana aortopulmonar.
Hallazgos: Situs solitus bronquial, visceral y atrial. Concordancia auriculoventricular y ventrículo arterial. Drenaje venoso sistémico y pulmonar normal. Cámaras cardíacas de tamaño conservado. No se observa derrame pericárdico. Pequeños defectos en el septo interventricular, se identifica uno anterior en el tercio medio de 1,4 mm, otro en la pared apical de 1 mm y el mayor apical de 1,5 mm. Pequeño foramen oval permeable. Dilatación del tronco de la arteria pulmonar, mide 6,4 mm y la relación aortopulmonar es mayores de 1. Las ramas pulmonares derecha e izquierda están permeables, la derecha mide 3 x 2,6 mm y la izquierda mide 2,7 x 2,8 mm. Arborización pulmonar periférica adecuada. Raíz aórtica de calibre normal. El origen de las arterias coronarias impresiona normal. No se observa comunicaciones anómalas entre la aorta y la arteria pulmonar o sus ramas. Arco aórtico izquierdo. No se observa coartación ni ductus permeable. Aorta descendente de calibre normal. No se observa colaterales sistémico - pulmonares. Vía aérea principal permeable. Pequeño bronquio traqueal para el segmento apical del lóbulo superior derecho. Tubo traqueal a 12 mm de la carina. Atelectasia de los lóbulos inferiores.
Impresión: Dilatación de la arteria pulmonar, sugerente de hipertensión pulmonar. Comunicaciones intraventriculares pequeñas múltiples. Pequeño bronquio traqueal derecho.